Informe de TC de tórax

Descripción de hallazgos:
Aorta torácica de calibre y trayecto conservados en todos sus segmentos. Tenues placas ateromatosas en aorta torácica descendente. Segmento Medida (mm) Anillo valvular aórtico 27 x 23 Porción sinusal 35 x 33 x 33 Unión sino-tubular 30 x 32 Aorta ascendente proximal 33 x 33 Aorta ascendente distal 31 x 31 Arco aórtico transverso 26 x 25 Arco aórtico distal 25 x 24 Istmo 23 x 23 Aorta descendente 23 x 24 Aorta infradiafragmática 22 x 23 Aorta a la altura del tronco celíaco 21 x 21 Aorta a la altura de la arteria mesentérica superior 20 x 20 Aorta a la altura de las arterias renales 19 x18 Grandes vasos mediastínicos de calibre y trayecto normales. Pequeñas placas ateromatosas en arteria subclavia izquierda y en origen de la arteria subclavia derecha. Tronco de la arteria pulmonar de 23 mm de diámetro. Corazón de tamaño normal. Calcificaciones en coronaria derecha. No se observan adenopatías mediastínicas. Pericardio sin alteraciones. Pequeños engrosamientos pleurales apicales derechos, de aspecto residual. Árbol traqueo-bronquial principal permeable. Pulmones adecuadamente insuflados, sin imágenes de condensación. Nódulo sólido de 2 mm en el lóbulo superior derecho (imagen 90). Nódulo paracisural izquierdo de 4 mm, con el aspecto de un linfonodo intrapulmonar. Lesión esclerótica en séptimo arco costal derecho, de aspecto indeterminado.

Impresión diagnóstica:
Examen sin evidencia de coartación aórtica. Ateromatosis aorto- coronaria y de vasos supraaórticos. Lesión esclerótica en el séptimo arco costal derecho, de aspecto indeterminado.